TC de tórax

Hallazgos:
Examen técnicamente adecuado, con buena opacificación del tronco arterial pulmonar y sus ramas. No se reconocen defectos de llene el árbol arterial pulmonar compatibles con trombos. El tronco de la arteria pulmonar mide 20 mm. Corazón de tamaño normal, con relación VD/ VI menor a 1. Grandes vasos mediastínicos de trayecto y calibre normales. Pleura y pericardio sin alteraciones. No se identifican adenopatías mediastínicas ni hiliares. Tráquea y bronquios principales permeables, con secreciones traqueales y leve engrosamiento bronquial perihiliar bilateral. No se observan focos de condensación pulmonar. Tampoco nódulos pulmonares sospechosos. Atelectasias subsegmentarias bibasales. Leve enfisema paraseptal en lóbulos superiores. Leve aumento de tamaño de la glándula tiroides. Incidentalmente en imágenes visibles de abdomen, se observa un aparente nódulo suprarrenal derecho e imagen de aspecto quístico renal izquierda, ambos no caracterizables en este estudio. Pequeña hernia hiatal por deslizamiento. Contenido denso vesicular porcialmente caracterizable, puede colelitiasis.

Impresión:
Examen sin evidencia de tromboembolismo pulmonar. Leve enfisema pulmonar. Leve engrosamiento bronquial bilateral y secreciones traqueales. Bocio.